TC DE TÓRAX
HALLAZGOS: Árbol tráqueo-bronquial principal permeable. Grandes vasos mediastínicos de trayecto y calibre normal. Extenso neumotórax derecho, con atelectasia completa del pulmón ipsilateral y desplazamiento mediastínico contralateral. El pulmón derecho presenta además finas calcificaciones en su parénquima y una bula de 34 x 22 mm. en su tercio apical. Campo pulmonar izquierdo no presenta bulas, enfisema ni signos de compromiso intersticial. Leve derrame pleural derecho. No se observa linfonodos mediastínicos aumentados de tamaño. Corazón de tamaño normal. Área esclerótica mal delimitada en porción lateral derecha del cuerpo vertebral D3
IMPRESIÓN: Neumotórax a tensión derecho. Bula apical derecha.